Hallazgos: Árbol traqueobronquial principal permeable. No se observa focos de condensación ni nódulos pulmonares sospechosos. Superficies pleurales y pericardio sin alteraciones. Corazón de tamaño normal. Grandes vasos mediastínicos de trayecto y calibre normales. El tronco de la arteria pulmonar mide aproximadamente el 22 cm. Adenopatía de la para-esofágica izquierda de 15 mm de diámetro en el eje menor. El tejido tímico en el espacio prevascular no muestra variaciones. No se observan lesiones óseas traumáticas destructivas en el esqueleto visualizado.
Impresión: Adenopatía de para-esofágica izquierda. Resto de estudio sin variaciones.